TOMOGRAFÍA COMPUTADA DE TÓRAX
HALLAZGOS: Vía aérea principal permeable. No se observa focos de condensación ni nódulos pulmonares sospechosos. No se identifica derrame pleural. Grandes vasos del mediastino permeables y de calibre conservado. Corazón de tamaño normal. No se observa adenopatías mediastínicas, hiliares ni axilares. Esqueleto torácico sin lesiones destructivas ni neumáticas.
IMPRESIÓN: Sin hallazgos patológicos.